Hallazgos: Examen técnicamente adecuado, con buena opacificación de la arteria pulmonar y sus ramas. No se observan defectos de llene en el árbol arterial pulmonar compatibles con trombos. Tronco de la arteria pulmonar de 29 mm de diámetro. Relación VD/VI < 1. Ambos valores en rango normal. Cambios postquirúrgicos recientes. Sondas de drenaje en lecho quirúrgico. Grandes vasos mediastínicos sin alteraciones. Placas de ateroma aórticas calcificadas No se observan linfonodos mediastínicos aumentados de tamaño. Cardiomegalia. Leve derrame pericárdico.Escaso derrame pleural laminar a derecha. Árbol traqueo-bronquial principal permeable. Pulmones poco insuflados, focos de condensación basales bilaterales.
Impresión: Examen sin evidencias de tromboembolismo pulmonar. Cambios postquirúrgicos. Focos de condensación basales bilaterales. Leve derrame pericardico. Ateromatosis cálcica aórtica.